TC de tórax

Hallazgos:
Árbol traqueo-bronquial principal permeable. No se observa imágenes de condensación. Nódulo sólido de 3 mm en segmento apical de LSD (imagen 41), sin cambios. No han aparecido otros nódulos. Superficies pleurales y pericardio sin alteraciones. Corazón de tamaño normal. Grandes vasos mediastínicos de trayecto y calibre normales. Placa de ateroma calcificada en cayado aórtico. No se observa linfonodos mediastínicos ni axilares aumentados de tamaño. Esqueleto torácico sin lesiones infiltrativas ni traumáticas evidentes. Reservorio de quimioterapia en plano subcutáneo de región pectoral izquierda, con extremo distal de su catéter en vena cava superior.

Impresión:
Pequeño nódulo pulmonar derecho, estable. Ateromatosis aórtica.